TOMOGRAFÍA COMPUTADA DE TÓRAX
HALLAZGOS: Árbol traqueo-bronquial principal permeable. Masa de partes blandas hiliar izquierda, de aspecto neoplásico. Mide aproximadamente 59 x 50 x 75 mm en sus diámetros principales. Invade los bronquios segmentarios para el LSI y subsegmentario superior de la língula, produciendo atelectasia obstructiva parcial a estos niveles. Envuelve la arteria pulmonar y bronquio principal izquierdos, sin estenosarlos ni invadirlos. Contacta la pleura mediastínica, la que se ve engrosada, e invade el mediastino a este nivel, contactando el cayado aórtico en su aspecto inferior, sin invadirlo. Otra masa redondeada de 28 x 34 x 43 mm en el LII. Adenopatías paratraqueales inferiores, subaorticas, subcarinales, paraesofágicos, paracardiacos y retrocrurales de hasta 26 mm en su eje menor. Derrame pleural izquierdo de moderada cuantía, sin signos de tabicación, con atelectasia parcial pasiva del LII. Corazón de tamaño normal. Aorta y arteria pulmonar de calibre normal. Esqueleto torácico sin lesiones traumáticas ni infiltrativas evidentes.
IMPRESIÓN: Masa hiliar izquierda de aspecto neoplásico. Otra masa pulmonar del LII, puede tener similar origen o corresponder a una condensación. Derrame pleural izquierdo moderado. Adenopatías mediastínicas y retrocrurales.